INFORME DE TC DE TÓRAX

DESCRIPCIÓN DE HALLAZGOS:
Árbol traqueo-bronquial principal permeable. Engrosamiento bilateral de las paredes bronquiales. Disminución de calibre de la porción proximal del bronquio para el lóbulo medio. Pulmones con severo enfisema centrolobulillar y paraseptal. No se observan imágenes de condensación. Nódulo de 3 mm en segmento medial del lóbulo medio (imagen 82). Nódulos de hasta 4 mm en segmentos apicoposterior del lóbulo superior y basal lateral del lóbulo inferior a izquierda, que impresionan corresponder a fenómenos de impactación mucosa. Superficies pleurales y pericardio sin alteraciones. Corazón de tamaño normal. Grandes vasos mediastínicos de trayecto y calibre normales. Calcificaciones parietales en aorta torácica, arterias coronarias y ramas supraaórticas. El tronco de la arteria pulmonar mide 26 mm. Tiroides aumentada de tamaño en forma difusa. Linfonodo retrocrural derecho de 8 mm. Restantes linfonodos mediastínicos de tamaño normal. Esqueleto torácico sin lesiones.

IMPRESIÓN:
Severo enfisema pulmonar. Pequeño nódulo pulmonar derecho de naturaleza indeterminada. Disminución de calibre del bronquio para el lóbulo medio, inespecífica. Ateromatosis cálcica de la aorta, coronarias y troncos supraaórticos. Bocio difuso.